TC de tórax
Descripción de hallazgos: Vía aérea principal permeable. No se observa imágenes de condensación. Opacidades reticulares - vidrio esmerilado pulmonares bilaterales, de predominio periferico y mayores a derecha, que han aumentado levemente respecto a examen previo. Nódulos pulmonares bilaterales, el mayor de 8 mm en el segmento apical del lobulo superior derecho, que no han variado significativamente de tamaño respecto a examen previo. No se observa derrame pleural ni neumotórax. Grandes vasos mediastínicos de calibre conservado, con placas de ateromas parietales aórticas y en troncos supraaórticos. Corazón de tamaño conservado. Extensas calcificaciones en el plano valvular mitral. Linfonodos mediastínicos de tamaño conservado, algunos de ellos calcificados. Glándula tiroides aumentada de tamaño en forma difusa.
Impresión diagnóstica: Nódulos pulmonares bilaterales estables en tamaño. Opacidades reticulares y en vidrio esmerilado, pulmonares bilaterales según lo descrito, que han progresado y sugieren enfermedad pulmonar difusa. Ateromatosis cálcica aórtica y de troncos supraaórticos. Signos de valvulopatía mitral. Bocio.